Hallazgos: Se logra adecuada opacificación de la arteria pulmonar y sus ramas segmentarias. No se observan defectos de llene luminales sugerentes de trombo. Arteria pulmonar de calibre normal (26 mm)a nivel de la bifurcación. Cámaras cardiacas de tamaño normal, sin desviación de septo y con relación VD/VI menor a 1. Grandes vasos mediastínicos de trayecto y calibre normal. Árbol tráqueo-bronquial principal permeable. Pulmones regularmente insuflados, sin imágenes de condensación. Bandas atelectásicas basales izquierdas. No se observa derrame pleural ni neumotorax. No se observa linfonodos mediastínicos aumentados de tamaño.
Impresión: Examen sin evidencias de tromboembolismo pulmonar.